Hallazgos:
Examen limitado por artefacto de movimiento. Tráquea y vía aérea principal, permeables. Hipoinsuflación pulmonar. Foco de condensación en ambas bases pulmonares hacia los segmentos posteriores, asociado a derrame pleural y pérdida del volumen pulmonar. En el segmento apical del lóbulo superior derecho se identifica otro foco de condensación periférico. Los hallazgos descritos no se encontraban presentes en el examen previo. No se identifica neumotórax. Grandes vasos de calibre normal. Corazón levemente aumentado de tamaño. No se identifican linfonodos mediastínicos aumentados de tamaño. Aorta torácica de calibre normal. Vía venosa en vena cava superior

Impresión:
Focos de condensación bilaterales no visibles en examen previo. Derrame pleural bilateral.